Tomografía computada de tórax
Hallazgos: Deterioro ventilatorio, alza de parámetros inflamatorios, se cuenta con tomografía del 13 de diciembre. Hallazgos. Adecuado contraste de la arteria pulmonar y sus ramas, defectos de lleno centrales en ramas subsegmentarias apicales del lóbulo superior derecho, segmentarias y subsegmentarias mediales del lóbulo medio compatibles con trombos. El tronco de la arteria pulmonar mide 26 mm. Corazón de tamaño normal, no se observa derrame pericárdico. Aorta permeable de calibre normal. No se observa derrame pleural. Pequeña hernia hiatal por deslizamiento. No se identifican adenopatías. Vía aérea central permeable. El compromiso pulmonar ha evolucionado a vidrio esmerilado con engrosamiento septal difuso, tanto peribroncovascular como periférico, siendo mayor en extensión que en examen anterior pero prácticamente se han resuelto los focos de condensación, sólo persisten focos pequeños periféricos en el lóbulo superior izquierdo y en el lóbulo inferior a derecha. Resto del examen sin nuevos hallazgos que consignar.
Impresión: Tromboembolismo pulmonar agudo segmentario y subsegmentario derecho, sin signos de sobrecarga ventricular derecha. Evolución del compromiso pulmonar a vidrio esmerilado, con mayor extensión pero significativa resolución de las condensaciones.